Tomografía computada de tórax

Hallazgos:
Árbol traqueo-bronquial principal permeable. Patrón reticular de predominio basal y periférico asociado a bronquiolectasias por tracción y panalización hacia las bases. Nódulo de 3 mm en el segmento anterior del LSI (imagen 110) de aspecto inespecífico. No se identifican focos de condensación. Superficies pleurales y pericardio sin alteraciones. Corazón de tamaño aumentado. Grandes vasos mediastínicos de trayecto y calibre normales. Placas mixtas en el arco aórtico y placas calcificadas en el origen de la arteria coronaria derecha. No se observan linfonodos mediastínicos aumentados de tamaño. Esqueleto torácico sin lesiones infiltrativas.

Impresión diagnóstica:
Enfermedad pulmonar intersticial con patrón UIP. Nódulo pulmonar en el segmento anterior del LSI de aspecto inespecífico.